Descripción de hallazgos: Arbol tráqueo bronquial principal permeable, presencia de escasas secreciones en el lumen del bronquio derecho, bronquiectasias cilíndricas con impactación mucosa en el lóbulo medio y la língula. Pequeñas opacidades lineales y nodulares subpleurales en lóbulos superiores, sin variación. No hay derrame pleural ni pericárdico. No se observa engrosamiento de las superficies pleurales. Corazón de tamaño normal.
Impresión: Sin variación significativa respecto a estudio previo.